Informe de TC de tórax
Descripción de hallazgos: Examen técnicamente adecuado, con buena opacificación de la arteria pulmonar y sus ramas. No se observan defectos de llenado en el árbol arterial pulmonar compatibles con trombos. Tronco de la arteria pulmonar de 25 mm de diámetro. Cámaras cardiacas de tamaño conservado, con relación VD/VI < 1. No se observa derrame pericárdico. Tenues calcificaciones coronarias. Grandes vasos mediastínicos sin alteraciones. Calcificaciones en aorta descendente. Adenopatías hiliares derechas de hasta 11 mm de diámetro en el eje corto. Superficies pleurales sin alteraciones. Árbol traqueo-bronquial principal permeable. Leve engrosamiento bronquial difuso, más prominente hacia lóbulos inferiores. Pulmones adecuadamente insuflados. Foco de relleno alveolar y vidrio esmerilado de distribución periférica y, en menor medida, peribroncovascular, en lóbulo inferior derecho. No se observan nódulos de aspecto sospechoso. Esqueleto torácico sin lesiones de aspecto agresivo. Cambios degenerativos en columna dorsal.
Impresión diagnóstica: Sin evidencias de tromboembolismo pulmonar. Foco de relleno alveolar y vidrio esmerilado unilobar, patrón atípico para COVID 19. Ateromatosis coronaria y aórtica.